Tomografía computada de tórax

Hallazgos:
Vía aérea principal permeable. Pulmones adecuadamente insuflados. Leve enfisema centroacinar y paraseptal de predominio lóbulos superiores. No se identifican imágenes de condensación ni nódulos sospechosos. Dos pequeños nódulos calcificados en el segmento anterior del lóbulo superior izquierdo, aspecto benigno. Superficies pericárdicas y pleurales sin alteraciones. Corazón de tamaño normal. Grandes vasos mediastínicos de calibre y trayecto conservados. Pequeña placa ateromatosa parcialmente calcificada en arco aórtico. No se observan adenopatías hiliares o mediastínicas. Esqueleto torácico sin lesiones agresivas. Hernia hiatal por deslizamiento.

Impresión diagnóstica:
Enfisema pulmonar. Ateromatosis aórtica.